TC de tórax
Descripción de hallazgos: Árbol traqueo-bronquial principal permeable. Pulmones sin imágenes de condensación ni vidrio esmerilado. Pequeños quistes pulmonares aéreos de pared fina de hasta 9 mm en el lóbulo inferior izquierdo, sin cambios. Ha aparecido una opacidad pulmonar en el segmento basal medial del lóbulo inferior derecho en contacto con el diafragma, alargada y con incurvación de las estructuras broncovasculares, de aproximadamente 14 mm (287) y un nódulo de 8 mm en el segmento basal anteromedial del lóbulo inferior izquierdo (145). Pequeño nódulo de 3 mm en el segmento lingular inferior (229). No se observa derrame pleural ni neumotórax. Corazón de tamaño normal. No se identifica derrame pericárdico. Grandes vasos mediastínicos de trayecto y calibre normales. No se observan linfonodos mediastínicos, hiliares ni axilares aumentados de tamaño. Esqueleto torácico sin lesiones infiltrativas ni traumáticas. Catéter venoso de inserción periférica derecho con extremo distal en vena cava superior. Nódulo tiroideo derecho de aproximadamente 18 mm.
Impresión: Aparición de una opacidad pulmonar focal basal derecha y dos pequeños nódulos pulmonares izquierdos, de naturaleza indeterminada. Nódulo tiroideo derecho.